TOMOGRAFÍA COMPUTADA DE TÓRAX
HALLAZGOS: Árbol traqueo-bronquial principal permeable. Opacidades reticulares intralobulillares en ambos campos pulmonares, con panalización de predominio periférico y con gradiente apico-basal, en forma bilateral, sin cambios respecto a estudio previo. Bronquiectasias por tracción mayor en ambas bases. No se observan condensaciones ni nódulos mayores a 4 mm. Superficies pleurales y pericardio sin alteraciones. Corazón de tamaño normal. Grandes vasos mediastínicos de trayecto normales, con arteria pulmonar de calibre limite normal alto, mide 29 mm. Placa de ateroma calcificada en el aspecto inferior del arco aórtico. No se observan linfonodos mediastínicos aumentados de tamaño. Esqueleto torácico sin lesiones. Hernia hiatal por deslizamiento. Calcificaciones retroperitoneales, que pueden corresponder a linfonodos calcificados.
IMPRESIÓN: Enfermedad pulmonar difusa, con patrón consistente UIP, sin cambios significativos respecto a estudio previo. Hernia hiatal por deslizamiento. Tenue ateromatosis cálcica en el aspecto inferior del arco aórtico.